Informe de TC de tórax

Descripción de hallazgos:
En el territorio vascular pulmonar no se observan defectos de llene que sugieran tromboembolismo. El tronco de la arteria pulmonar tiene calibre normal y la relación ventrículo derecho-ventrículo izquierdo es menor de 1. Tráquea y bronquios principales permeables. Moderado derrame pleural bilateral asociado a condensación atelectásica bibasal. No se observan otros focos de condensación. Grandes vasos de configuración normal. Corazón de tamaño conservado. Grandes vasos de configuración normal. Hernia hiatal por deslizamiento. El esófago presenta abundante contenido líquido y gas en su interior. Neumoperitoneo.

Impresión:
Examen sin hallazgos sugerentes de tromboembolismo pulmonar. Derrame pleural bilateral asociado a condensación atelectásica.